Tomografía computada de tórax
Hallazgos: Tráquea y bronquios principales permeables, con engrosamiento mucoso e impactación bilateral en segmentos basales ,asociado a atelectasias subsegmentarias de predominio basal y opacidades de esmerilado de predominio en lóbulos superiores. No se observa imagen de condensación ni nódulos mayores de 5 mm. Atelectasias subsegmentarias bilaterales de predominio lóbulos inferiores. Enfisema centrolobulillar y paraseptal difuso. No se observa neumotórax ni derrame pleural. Enfisema plmonar. Corazón de tamaño normal. Grandes vasos mediastínicos de trayecto conservado. Ateromatosis calcificada aórtica. No se observa linfonodos mediastínicos aumentado de tamaño. Esqueleto torácico sin lesiones traumáticas ni destructivas evidentes.
Impresión diagnóstica: Engrosamiento bronquial reflejando enfermedad de la vía aérea. La impactación mucosa asociada a opacidades en el esmerilado que pudiese corresponder a etiología inflamatorio- infecciosa. Enfisema pulmonar.